Informe de TC de tórax
Hallazgos: Tráquea y bronquios permeables. Quiste enfisematoso en el lóbulo superior derecho, sin variaciones. Nódulo de 3 - 4 mm en el lóbulo medio, sin cambios al comparar con estudio anterior. Opacidad alargada en la língula, también sin cambios. No se observan focos de condensación. Superficies pleurales normales, sin derrame. Corazón y grandes vasos sin variaciones. No se observa adenopatías hiliares o mediastínicas. No se observan lesiones óseas destructivas.
Impresión: Pequeño nódulo pulmonar derecho estable al comparar con estudio anterior.